Informe de TC de tórax

Hallazgos:
Pequeño nódulo paracisural derecho de 4 mm, sin cambios de tamaño al comparar con estudio anterior del año 2008. No han aparecido otros nódulos. Cambios postquirúrgicos en el pulmón derecho. Superficies pleurales normales. Grandes vasos de configuración normal. La aorta ascendente mide 3.2 cm, la descendente 2.4 cm. El tronco de la arteria pulmonar mide 2.3 cm. Corazón de tamaño normal. Linfonodos hiliares y mediastínicos sin alteración.

Impresión diagnóstica:
Pequeño nódulo pulmonar derecho sin cambios al comparar con estudio anterior.